Descripción de hallazgos: Tráquea y bronquios principales permeables. Alteración difusa de la arquitectura pulmonar caracterizada por bronquiectasias y bronquiolectasias por tracción, quistes, opacidades reticulares y lineales irregulares, de distribución peribroncovascular. Se asocia algunas opacidades nodulares centrolobulillares. No se observa panalización. Grandes vasos mediastínicos de trayecto y calibre normal. Tronco de la arteria pulmonar mide 30 mm. Mínimas placas ateromatosas calcificadas aorticas. No se observa derrame pleural. Linfonodos mediastínicos levemente aumentados de tamaño, el de mayor tamaño subaórtico de 12 mm. Corazón de tamaño normal. No se observa derrame pericárdico. Superficies pleurales sin alteraciones. No hay derrame pleural. Esqueleto torácico sin lesiones infiltrativas ni traumáticas.
Impresión diagnóstica: Enfermedad pulmonar difusa fibrosa asociada a quistes pulmonares, con patrón inconsistente con UIP, a considerar neumonitis por hipersensibilidad dentro de los diferenciales.